Informe de TC de tórax
Descripción de hallazgos: Tráquea y bronquios principales permeables. En el parénquima pulmonar no se observan focos de condensación, nódulos ni signos de enfermedad intersticial. En el mediastino los grandes vasos presentan configuración y calibre normal. No se observan linfonodos hiliares o mediastínicos aumentados de tamaño.
Impresión diagnóstica: Examen sin hallazgos significativos.